TC DE TÓRAX

HALLAZGOS:
Árbol tráqueo-bronquial principal permeable. Tubo endotraqueal con su extremo distal a 50 mm de la carina. Grandes vasos mediastínicos de trayecto normal. Tronco de la arteria pulmonar mide 30 mm. Se observan defectos de llene que posiblemente podrían corresponder a trombos en este estudio no angiográfico, en la arteria pulmonar derecha, arteria interlobar derecha y los segmentos anterior del LSD, basal posterior del LID y basal posterior del LII. Opacidad de base pleural en el segmento basal lateral del LII. Nódulo sólido de 3 mm ubicado en LSD, sin cambios. Ha aparecido derrame pleural bilateral, de mayor cuantía a derecha, asociado atelectasias pasivas bibasales. No se observa linfonodos mediastínicos aumentados de tamaño. Corazón de tamaño normal. Derrame pericárdico, de leve mayor cuantía que examen previo. Ateromatosis coronaria.

IMPRESIÓN:
Los hallazgos descritos posiblemente corresponden a signos de tromboembolismo pulmonar multisegmentario, en este estudio no angiográfico. Derrame pleural bilateral, de mayor cuantía a derecha, asociada a atelectasias bibasales. Leve derrame pericárdico. Ateromatosis coronaria.